TC de tórax

Hallazgos:
Árbol traqueo-bronquial principal permeable. No se observa imágenes de condensaciones ni nódulos pulmonares sospechosos. Dos nódulos calcificados de hasta 3 mm en segmentos anterior y posterior del lóbulo superior derecho. Superficies pleurales y pericardio sin alteraciones. Corazón de tamaño normal. Grandes vasos mediastínicos de calibre y trayecto conservado. No se observa adenopatías mediastínicas ni hiliares. Adenopatía axilar derecha de 23 x 35 mm. Esqueleto torácico sin lesiones traumáticas ni infiltrativas evidentes.

Impresión:
Adenopatía axilar derecha inespecífica.